Informe de TC de tórax

Hallazgos:
Aorta torácica de trayecto conservado, presenta un calibre normal en todos sus segmentos, pero discretamente mayor respecto a estudio previo. Se observa además un engrosamiento parietal difuso leve concéntrico de la aorta torácica en todos sus segmentos asociado a discreto realce relfejando un compromiso inflamatorio de mayor extensión respecto a estudio previo. Medidas de la aorta: Segmento Medida (mm) Anillo valvular aórtico 24 Porción sinusal 31 Unión sino-tubular 26 Aorta ascendente proximal 32 Aorta ascendente distal 33 Arco aórtico transverso 30 Arco aórtico distal 27 Istmo 24 Aorta descendente 26 Troncos supra-aórticos son de calibre y trayecto normales, en segmentos visibles. Estenosis relativa de arteria subclavia izquierda que pudiera ser posicional. No se observan dilataciones aneurismáticas en los segmentos vasculares evaluables. Tronco de la arteria pulmonar de 22 mm de diámetro, sin cambios. Corazón de tamaño normal. No se observan linfonodos mediastínicos aumentados de tamaño. No se identifica derrame pleural. Pericardio sin alteraciones. Árbol traqueo-bronquial principal permeable. Parénquima pulmonar sin focos de condensación ni nódulos sospechosos. Esqueleto torácico sin lesiones óseas destructivas ni infiltrativas evidentes. Nódulo tiroideo derecho de 9 mm.

Impresión:
Signos de aortitis con compromiso de mayor extensión respecto a estudio previo.